Tomografía computada de tórax

Hallazgos:
Tráquea y bronquios permeables, de calibre conservado. Nódulo de 3 mm en el segmento anterior del lóbulo superior izquierdo. Granuloma calcificado en el lóbulo inferior izquierdo. Nódulo de 3 mm en el segmento apical del lóbulo superior derecho. Pequeño nódulo con densidad en vidrio esmerilado de 4 mm, en el segmento posterior del lóbulo inferior izquierdo. No se observan focos de condensación. Superficies pleurales normales. La aorta ascendente mide 30 mm y la descendente 26 mm. el tronco de la arteria pulmonar principal mide 20 mm. Corazón de tamaño normal. Pericardio sin alteraciones. Calcificaciones parietales aórticas. Linfonodos mediastínicos normales.

Impresión diagnóstica:
Pequeños nódulos pulmonares de naturaleza indeterminada. Arteriosclerosis aórtica.